Informe de TC de tórax
Descripción de hallazgos: Tráquea y bronquios principales permeables. Atelectasias subsegmentarias bibasales y en la língula. No se observa imágenes de condensación ni nódulos sospechosos. Moderado derrame pleural izquierdo. Pericardio sin alteraciones. Corazón de tamaño normal. Grandes vasos mediastínicos de trayecto y calibre normales. No se observan linfonodos mediastínicos aumentados de tamaño. Fractura reciente del 10, 11 y 12 arco costal posterior izquierdos. La fractura del 11° arco costal posterior está cabalgada. Fractura del 11 arco costal posterior derecho, con cambios reparativos parciales.
Impresión: Fracturas costales. Moderado derrame pleural izquierdo. Atelectasias subsegmentarias bibasales y en la língula.